Tomografía computada de tórax

Descripción de hallazgos:
Traquea y bronquios principales permeables y de calibre normal. Secreciones en el lumen traqueal. En el parénquima pulmonar se observan varios pequeños nódulos, cuatro en el lóbulo medio, tres en el lóbulo inferior derecho, tres en el lóbulo superior izquierdo y cuatro en el lóbulo inferior izquierdo. El mayor de ellos se ubica en el límite entre el segmento superior y anterior del lóbulo superior derecho y mide 4 mm. No se observan focos de condensación. Escasos signos de enfisema pulmonar. Superficies pleurales normales. Grandes vasos de configuración y calibre normal. Ateromatosis aórtica. Corazón de tamaño normal. Ateromatosis de arterias coronarias. No se observa linfonodos hiliares o mediastinicos aumentados de tamaño. Glándulas suprarrenales normales.

Impresión diagnóstica:
Pequeños nódulos pulmonares bilaterales de aspecto tomográfico indeterminado. Se sugiere controlar. Ateromatosis aórtica y de arterias coronarias.